Informe de TC de tórax

Hallazgos:
Vía aérea principal permeable. Fina membrana longitudinal traqueal baja. No se observa focos de condensación ni nódulos sospechosos. Pequeño nódulo apical derecho sugerente de impactación mucosa (imagen 72). Bandas atelectásicas bibasales. Leve enfisema paraseptal y trazas de centroacinar. Superficies pleurales sin alteraciones. Corazón de tamaño normal. Calcificaciones coronarias. Leve derrame pericárdico. Tronco de la arteria plumonar mide 30 mm de calibre con dilatación de sus ramas principales y calcificaciones parietales en el tronco. Calcificación prominente del trayecto del ductus arterioso. Aorta torácica elongada de calibre normal. Gruesas placas calcificadas en la pared de la aorta y vasos supraaórticos. No se observa linfonodos mediastínicos aumentados de tamaño. Nódulo tiroideo derecho denso de 7 mm. Hernia hiatal con ascenso del fondo gástrico al tórax, asociado a leve dilatación esofágica con contenido líquido. Calcificaciones mamarias izquierdas. Disminución de la densidad hepática. Lesión exofítica renal derecha de 31 mm, concordante con quiste en ecografía reciente. Divertículos de colon visibles sin signos de complicación. No se observa lesiones óseas de aspecto agresivo.

Impresión diagnóstica:
Enfisema pulmonar leve. Leve derrame pericárdico. Leve dilatación y calcificaciones parietales de la arteria pulmonar y sus ramas principales, sugerentes de hipertensión pulmonar. Ateromatosis aortocoronaria y supraaórtica. Hernia hiatal y leve dilatación esofágica. Pequeño nódulo tiroideo derecho. Esteatosis hepática. Quiste renal derecho. Divertículos de colon no complicados.